Hallazgos:
Árbol traqueo-bronquial principal permeable. Áreas de vidrio esmerilado bilaterales, de predominio en lóbulos inferiores, con bronquiectasias y bronquiolectasias por tracción, mayor a izquierda donde se observan áreas de condensación y retículo subpleural, mayor que en estudio previo. No se observa panalización. Numerosas opacidades en vidrio esmerilado centrolobulillares en las regiones superiores que estaba presente previamente. Patrón de atenuación en mosaico compatible con obstrucción de la vía aérea distal, más evidente en el lóbulo medio y língula, asociado a engrosamiento bronquial. No se identifica derrame pleural. Corazón de tamaño normal, pericardio sin alteraciones. Grandes vasos mediastínicos de calibre conservado. No se observa adenopatías mediastínicas, hiliares ni axilares. Esqueleto torácico sin lesiones óseas de aspecto agresivo.

Impresión diagnóstica:
Enfermedad pulmonar intersticial fibrosa, cuyas características son sugerentes de una enfermedad del colágeno. Signos de progresión al comparar con estudio previo.